TC de tórax
Descripción de hallazgos: Árbol traqueo-bronquial principal permeable. No se observan imágenes de condensación. Pequeños nódulos pulmonares en LM y ambos lóbulos inferiores, sin cambios significativos de tamaño ni forma. El de mayor tamaño mide 4 mm, ubicado en el LM (imagen 224). No se identifican nuevos nódulos pulmonares. Superficies pleurales y pericardio sin alteraciones. Corazón de tamaño normal. Calcificaciones de los vasos supraaórticos sin cambios. Resto de los vasos mediastínicos de trayecto y calibre normal. No se observa linfonodos mediastínicos aumentados de tamaño. Pequeños nódulos hipodensos tiroideos bilaterales, sin cambios. Hipercifosis dorsal, cambios degenerativos y focos de enostosis en columna dorsal sin cambios. Fracturas de aspecto antiguo por aplastamiento de cuerpos vertebrales D12 y L1 sin cambios. Hernias diafragmáticas posteriores, suturas metálicas en mediastino posterior e inferior y cambios postquirúrgicos de gastrectomía total, sin cambios. Reservorio de quimioterapia en hemitórax derecho con extremo distal de catéter insinuado en aurícula derecha.
Impresión: Pequeños nódulos pulmonares bilaterales sin cambios.